Informe de TC de tórax

Hallazgos:
Árbol tráqueo - bronquial principal permeable. No se observa imágenes de condensación. Persisten pequeños nódulos pulmonares en el segmento basal posterior del lóbulo inferior derecho de 4 mm (imagen 174), língula de hasta 3 mm (imagen 170) y segmento basal posterior del lóbulo inferior izquierdo de 3 mm (imágenes de 214 y 240), sin cambios. No han aparecido nódulos. No se identifica derrame pleural. Corazón de tamaño normal. Pericardio sin alteraciones. Grandes vasos mediastínicos de trayecto y calibre conservado. Placas de ateroma aórticas. Reservorio de quimioterapia en región pectoral izquierda cuyo extremo distal se encuentra en el tronco venoso braquiocefálico izquierdo. Imagen nodular con atenuación de agua, de 19 x 11 mm en el espacio prevascular, en íntimo contacto con el pericardio, presente ya en estudio previo, sin cambios significativos. No se observa adenopatías mediastínicas. Linfonodos hiliares bilaterales de hasta 7 mm a derecha, sin cambios. No se observa lesiones óseas traumáticas ni destructivas en el esqueleto óseo torácico.

Impresión:
Control de nódulos pulmonares bilaterales, los cuales demuestran estabilidad respecto a estudio disponible de julio 2016. Ateromatosis aórtica. Lesión quística del mediastino anterior, que puede corresponder a quiste pericárdico, sin cambios.